Tomografía computada de tórax

Antecedentes:
Control nódulos pulmonares inespecíficos, tumor ampolla de Vater.

Hallazgos:
Vía aérea principal permeable. No se observa condensaciones ni derrame pleural. Nódulo pulmonar sólido de 5 mm en el segmento anterior del lóbulo superior derecho, sin variaciones. No se observa otros nódulos mayores de 5 mm. Mínimo engrosamiento septal en la periferia del lóbulo medio, inespecífico y sin variaciones. Grandes vasos del mediastino permeables y de calibre conservado. Corazón de tamaño normal, no se observa derrame pericárdico. No se identifica adenopatías. Pequeños nódulos hipodensos tiroideos derechos. No se observa lesiones óseas destructivas.

Impresión:
Pequeño nódulo pulmonar del lóbulo superior derecho, estable.